TC de tórax
Hallazgos: Árbol tráqueo-bronquial principal permeable. Pulmones bien insuflados, sin imágenes de condensación. Opacidad en banda en lóbulo superior izquierdo de aspecto cicatricial y algunas atelectasias subsegmentarias bibasales. Pequeño nódulo triangular en el lóbulo medio de 3 mm. Granuloma calcificado basal izquierdo. No se observa derrame pleural ni neumotórax. Grandes vasos mediastínicos de trayecto y calibre normal. Algunas placas parietales aórticas calcificadas. No se observa linfonodos mediastínicos aumentados de tamaño. Corazón de tamaño normal. Cambios quirúrgicos mamarios bilaterales.
Impresión: Banda de aspecto cicatricial en lóbulo superior izquierdo. Ateromatosis aórtica.